Informe de TC de tórax
Hallazgos: Examen técnicamente adecuado, con buena opacificación de la arteria pulmonar y sus ramas. No se observan defectos de llene en el árbol arterial pulmonar compatibles con trombos. Tronco de la arteria pulmonar de 23 mm de diámetro. Cámaras cardiacas de tamaño conservado, con relación VD/VI < 1. No se identifica derrame pericárdico. Grandes vasos mediastínicos de calibre conservado. Ateromatosis calcificada aortocoronaria. Adenopatía subcarinal de 14 mm de diámetro menor y epipericárdica derecha de 8 mm. Leve derrame pleural bilateral, de densidad líquida, mayor a izquierda. Atelectasias subsegmentarias bibasales. Vía aérea principal permeable. No se observan imágenes de condensación ni nódulos pulmonares mayores de 5 mm. Discreta engrosamiento septal liso de predominio en lóbulos inferiores, que puede reflejar congestión pulmonar. Esqueleto torácico sin lesiones infiltrativas. Cambios degenerativos vertebrales multisegmentarios con calcificación parcial del ligamento longitudinal anterior. Hígado de forma y tamaño conservados, con disminución difusa de su densidad.
Impresión: Sin evidencia de tromboembolismo pulmonar. Leve derrame pleural bilateral, mayor a izquierda. Algunos signos de congestión pulmonar. Adenopatía subcarinal y epipericárdica derecha, indeterminadas. Esteatosis hepática.